TC de tórax
Hallazgos: Árbol tráqueo-bronquial principal permeable. Grandes vasos mediastínicos de trayecto y calibre normal. Se observan opacidades reticulares con áreas en vidrio esmerilado de predominio basal y posterior asociado a bronquiectasias, sin variación en relación a examen previo y desaparicion de los focos de condensacion peribroncovasculares y perifericos visibles en tomografia previa. Enfisema centrolobullilar y paraseptal de predominio en lóbulos superiores. Nódulos calcificados de aspecto benigno. No se observa derrame pleural. Corazón de tamaño normal.
Impresión: Desaparición de los focos de condensación cuyo patrón de distribución sugería OP. El patrón de fibrosis pulmonar no presenta variaciones significativas. Enfisema pulmonar moderado.